Tomografía computada de tórax

Descripción de hallazgos:
Árbol tráqueo-bronquial principal permeable. Grandes vasos mediastínicos de calibre y trayecto conservado. Pulmones adecuadamente insuflados, sin imágenes de condensación ni nódulos mayores de 3 mm. No se observa linfonodos mediastínicos aumentados de tamaño. No se observa derrame pleural ni neumotórax. Corazón de tamaño normal. No se observa derrame pericárdico.

Impresión diagnóstica:
Examen sin hallazgos de significado patológico.